Descripción de hallazgos: Vía aérea principal permeable. No se observan focos de condensación. No se observa derrame pleural. Aorta torácica de calibre conservado. El tronco de la arteria pulmonar mide 30 mm. Corazón de tamaño normal. Linfonodos mediastínicos e hiliares de tamaño normal.
Impresión diagnóstica: Examen sin evidencias de diseminación intratorácica de enfermedad de base.